Hallazgos: Árbol traqueo-bronquial principal permeable. Campo pulmonar izquierdo de volumen disminuido, determinando desviación de las estructuras mediastínicas hacia ipsilateral, identificándose en el parénquima pulmonar a nivel del lóbulo superior, língula y lóbulo inferior, focos de condensación con algunas áreas en vidrio esmerilado asociado, impresionando los del lóbulo inferior izquierdo de distribución broncocéntrica. También se observan algunas áreas de vidrio esmerilado y relleno alveolar en segmento basal posterior del lóbulo inferior derecho. Atelectasias subsegmentarias hacia las zona de declive en los segmentos posteriores del lóbulo superior derecho y lóbulo inferior ipsilateral, probablemente por fenómenos hipoventilatorios. Superficies pleurales y pericardio sin alteraciones. Corazón de tamaño aumentado. Aumento del diámetro el tronco de la arteria pulmonar, mide 34 mm. Vasos supraaórticos elongados. Restantes grandes vasos mediastínicos de trayecto y calibre normales. Ateromatosis cálcica aórtica y de vasos supraaórticos. No se observan linfonodos mediastínicos aumentados de tamaño. Secuela de fracturas en el arco posterior 4,5 y 6° costal a derecha. Hernia hiatal por deslizamiento.
Impresión: Focos de condensación multilobar que puede estar en el contexto de cuadro inflamatorio-infeccioso. Aumento del diámetro de la arteria pulmonar, lo que puede reflejar algún grado de hipertensión pulmonar. Cardiomegalia. Ateromatosis aórtica y de vasos supraaórticos. Secuelas de fracturas costales derechas. Hernia hiatal